TC de tórax
Descripción de hallazgos: Aorta torácica de trayecto y calibre conservados en todos sus segmentos, mide 25 mm a nivel de raíz aórtica, 24 mm aorta ascendente y 22 mm aorta descendente. No se observaba imágenes parietales hiperdensas ni flap de disección. Orígenes de los troncos supraaórticos, tronco celíaco, arteria mesentérica superior y arterias renales permeables. Tronco de la arteria pulmonar de calibre conservado, mide 24 mm de diámetro. No se observan defectos de llene en el árbol arterial pulmonar compatibles con trombos. Corazón de tamaño normal. Pequeñas calcificaciones coronarias. Linfonodos mediastínicos de tamaño normal. Pequeños linfonodos hiliares bilaterales de hasta 6 mm, inespecíficos. Árbol tráqueo bronquial principal permeable. No se observan imágenes de condensación ni nódulos sospechosos. Pequeño nódulo poligonal de 3 mm en el segmento anterior de LSI. Bandas atelectásicas bibasales. No se observa derrame pleural. Esqueleto torácico sin lesiones destructivas.
Impresión: AngioTC de tórax sin hallazgos patológicos. Atelectasias subsegmentarias bibasales.